TOMOGRAFÍA COMPUTADA DE TÓRAX

DESCRIPCIÓN DE HALLAZGOS:
Vía aérea central permeable. Parénquima pulmonar adecuadamente insuflado, sin imágenes de condensación ni nódulos, leve enfisema. No hay alteración de la pleura, ni pericardio. Arteria pulmonar de calibre normal, presentando defectos netos en rama interlobar izquierda, de lóbulo superior izquierdo, y la segmentarias basales del lóbulo inferior derecho, suboclusivos compatible con tromboembolismo. Corazón de tamaño normal, sin dilatación de VD. No hay adenopatías mediastínicas. No observo lesiones óseas destructivas.

IMPRESIÓN:
No se demostró diseminación torácica. Tromboembolismo pulmonar, sin signos de sobrecarga del VD.